Descripción de hallazgos:
Árbol traqueo-bronquial principal permeable. No se observa imágenes de condensación ni nódulos sospechosos. Engrosamiento pleuropulmonar de las regiones apicales de los lóbulos superiores. No se identifica derrame pleural ni pericárdico. Corazón de tamaño normal. Vasos mediastínicos de tamaño y calibre conservado. Dilatación leve de arterias bronquiales hasta 3 mm. No se identifica linfonodos mediastínicos aumentados de tamaño. Imagen redondeada de menor atenuación y bordes escleróticos de 9 mm en el cuerpo vertebral de T3, de aspecto no agresivo. Focos escleróticos pequeños en las plataformas vertebrales de T10 y T11.

Impresión:
Examen sin evidencia de diseminación torácica.